Informe de TC de tórax
Hallazgos: Árbol traqueo bronquial principal permeable. Respecto a control previo persisten múltiples nódulos pulmonares bilaterales de forma irregular, de similar tamaño y características que en el estudio previo, a modo de ejemplo aquel ubicado en segmento posterior del lóbulo superior derecho mide 13 mm, uno ubicado en el segmento superior del lóbulo inferior derecho mide 12 mm, un nódulo ovalado paracardíaco a nivel del segmento lingular superior a izquierda, mide 2,4 cm, estos nódulos no han variado significativamente respecto a control previo. Persiste una adenopatía pre vascular de 12 por 20 mm. No observo signos de linfangitis. No observo derrame pleural. No hay derrame pericárdico.
Impresión diagnóstica: Control de Ca de mama, con lesiones secundarias pulmonares y una adenopatía mediastínica. No hay variaciones significativas al comparar con estudio previo disponible.